TOMOGRAFÍA COMPUTADA DE TÓRAX
HALLAZGOS: Tráquea y bronquios principales permeables. No se han agregado áreas de condensación ni lesiones nodulares pulmonares. Persiste pequeño nódulo de 3 mm en segmento superior del lóbulo inferior izquierdo, sin variación. No se han agregado signos de enfermedad pulmonar intersticial en el presente estudio. No hay evidencias de derrame pleural. Corazón de tamaño normal. Hipodensidad subendocárdica ventricular izquierda, sin cambios. Arteria pulmonar de calibre conservado. Aorta calibre y trayecto normales. Tronco vasculares supraaórticos de calibre normales. No se han agregado adenopatías en mediastino. Esófago no dilatado. No se identifican lesiones óseas. Cálculo vesicular y nefrolitiasis derecha, sin variación.
IMPRESIÓN: Examen sin variación respecto del control previo.